Tomografía computada de tórax
Hallazgos: Arteria pulmonar adecuadamente opacificada, de calibre normal, permeable así como sus principales ramas, no se observan defectos de llene. Relación ventrículo derecho ventrículo izquierdo menor a uno. Traquea y bronquios principales permeables. Campos pulmonares bien expandidos. Atelectasias basales izquierdas, asociadas a leve cantidad de derrame pleural bilateral No se observa derrame pleural. Corazón de tamaño normal. Leve cantidad de derrame pericardico.
Impresión: Examen negativo para TEP. Leve derrame pericardico. Atelectasias basales izquierdas, asociadas a leve derrame pleural bilateral